Hallazgos:
Árbol traqueo-bronquial principal permeable. Leve engrosamiento de paredes bronquiales. Bronquiectasias cilíndricas en língula y segmentos basales del lóbulo inferior izquierdo. No se observa imágenes de condensación. Engrosamiento reticular intralobulillar subpleural difuso, de predominio en segmentos posteriores de lóbulos inferiores y en segmento anterior del lóbulo superior derecho, asociado a bronquielectasias por tracción. No se observa panal. Leve enfisema en lóbulos superiores centrolobulillar. Pequeños nódulos centrolobulillares en la língula, algunos con distribución en "en árbol en brote". Grandes vasos mediastínicos de trayecto y calibre normales. Placas de ateroma hipodensas en aorta y orígenes de troncos supraaórticos. Superficies pleurales y pericardio sin alteraciones. No se observa linfonodos mediastínicos aumentados de tamaño. Corazón de tamaño normal. Espondilosis dorsal. Esqueleto torácico sin lesiones traumáticas ni infiltrativas evidentes.

Impresión:
Enfermedad pulmonar intersticial con elementos de fibrosis, con patrón de posible UIP. Signos de bronquiolitis infecciosa en la língula. Enfisema pulmonar leve. Bronquiectasias en língula y lóbulo inferior izquierdo. Ateromatosis aórtica y de troncos supraaórticos.